Informe de TC de tórax
Hallazgos: Adecuado contraste de la arteria pulmonar y sus ramas principales. Dilatación y defectos de llene en rama lobar inferior izquierda, con extensión a ramas segmentarias, en ramas segmentarias del lóbulo superior izquierdo, posterior del lóbulo superior derecho, basales posterior, medial y anterior del lóbulo inferior derecho y en ramas subsegmentarias apical del lóbulo superior derecho, lóbulo inferior derecho y língula compatibles con trombos. Tronco arterial pulmonar de calibre normal. Corazón de tamaño conservado. No se observa derrame pericárdico. Linfonodos mediastínicos de tamaño normal. No se observa derrame pleural. Vía aérea principal permeable. No se observa focos de condensación ni nódulos pulmonares sospechosos. Esqueleto torácico sin lesiones destructivas. Pequeña calcificación axilar izquierda.
Impresión: Tromboembolismo pulmonar bilateral de aspecto agudo, sin signos de sobrecarga ventricular derecha.